Tomografía computada de tórax

Descripción de hallazgos:
Árbol traqueo-bronquial principal permeable. Bula subpleural apical derecha, de 40 mm. Nódulo subpleural en el segmento basal lateral izquierdo, de 4 mm (Imagen 43), probablemente un linfonodo intrapulmonar. No se observa focos de condensación ni nódulos de aspecto sospechoso. No se identifica engrosamiento ni derrame pleural. Tampoco hay signos de neumotórax. Corazón de tamaño normal. No se observa engrosamiento ni derrame pericárdico significativo. Dilatación de la raíz aórtica que alcanza los 66 mm de diámetro. Escasas calcificaciones en la pared aórtica en el cayado y en la raíz aórtica. El resto de los vasos mediastínicos son de trayecto y calibre conservados. No se observan adenopatías hiliares ni mediastínicas. Esqueleto torácico sin evidencia lesión ósea traumática ni destructiva.

Impresión:
Dilatación de la raíz aórtica, concordante con diagnóstico de anuloectasia. Bula apical derecha.